TC de tórax
Descripción de hallazgos: Aorta torácica permeable de calibre normal. Arterias mamarias simétricas, permeables y de calibre normal, no se observan signos de sangrado activo. El resto del examen no muestra cambios significativos.